INFORME DE TC DE TÓRAX
HALLAZGOS: Tráquea y bronquios de calibre normal, permeables. Persiste nódulo peribronquiolar de 3 mm (imagen 70) en el segmento apical del lóbulo superior derecho, sin cambios. No se han agregado nuevos nódulos pulmonares ni imágenes de condensación. Atelectasias subsegmentarias en lóbulo medio y língula. Quiste pulmonar aislado en lóbulo superior derecho, sin cambios. Superficies pleurales y pericardio sin alteraciones. Corazón con leve dilatación de cavidades derechas y del tronco de la arteria pulmonar, que mide 30 mm. Dilatación de la raíz y del istmo aórtico. Dispositivo de cierre del ducto arterioso. Restantes segmentos de la aorta torácica de calibre normal. Troncos vasculares supraaórticos sin alteraciones parietales significativas. No se identifican adenopatías en mediastino. Esqueleto torácico sin lesiones agresivas evidentes. Lesión esclerótica con contenido adiposo en sexto arco costal anterolateral izquierdo, sin cambios.
IMPRESIÓN: Pequeño nódulo pulmonar en el lóbulo superior derecho, estable. Dilatación de cavidades derechas cardíacas. Examen sin variaciones significativas respecto a control previo.